Tomografía computada de tórax

Hallazgos:
Árbol traqueo-bronquial principal permeable. Pulmones sin imágenes de condensación ni nódulos sospechosos. Banda parenquimatosa densa en el segmento antero-medial del LII. Superficies pleurales y pericardio sin alteraciones. Corazón de tamaño normal. Grandes vasos mediastínicos de trayecto y calibre normales. Presencia de tejido tímico remanente en el espacio prevascular. No se observan linfonodos mediastínicos aumentados de tamaño. Nódulo tiroídeo izquierdo parcialmente calcificado de 12 mm. Esqueleto torácico sin lesiones traumáticas ni infiltrativas evidentes.

Impresión:
Examen sin evidencias de diseminación torácica de su primario conocido.